Hallazgos:
Vía aérea central permeable. No se observa focos de condensación. Atelectasias subsegmentarias bibasales. Persiste nódulo de 5 mm en el segmento lateral del lóbulo medio, sin cambios de tamaño. No han aparecido nuevos nódulos. No se observa derrame pleural. Grandes vasos mediastínicos permeables y de calibre normal. Corazón de tamaño normal. Linfonodos mediastínicos normales. Pequeña hernia diafragmática posterior derecha, con contenido adiposo. Reservorio subcutáneo pectoral izquierdo con catéter con extremo distal en vena cava superior. Esqueleto torácico sin lesiones destructivas.

Impresión:
Pequeño nódulo pulmonar del lóbulo medio estable en tamaño.